TC de tórax

Descripción de hallazgos:
Árbol traqueo-bronquial principal permeable. Pulmones sin focos de condensación. Nódulos pulmonares bilaterales sólidos de distribución aleatoria, en número mayor de 10, el de mayor tamaño de 5 mm en el segmento basal posterior del lóbulo inferior izquierdo (imagen 193, serie 2). No se observa derrame pleural ni neumotórax. Tenue patrón de atenuación en mosaico pulmonar bilateral, que no se acentúa significativamente durante la espiración, inespecífico. Superficies pleurales y pericardio sin alteraciones. Corazón de tamaño normal. Grandes vasos mediastínicos de trayecto y calibre normales. No se observa linfonodos mediastínicos aumentados de tamaño. Esqueleto torácico sin lesiones traumáticas ni infiltrativas evidentes. No se visualiza el lóbulo tiroideo izquierdo. Pequeños nódulos hipodensos en el lóbulo derecho.

Impresión diagnóstica:
Pequeños nódulos pulmonares bilaterales de naturaleza indeterminada.